Tomografía computada de tórax

Hallazgos:
Árbol tráqueo-bronquial principal permeable. Grandes vasos mediastínicos de trayecto y calibre normal. Placas de ateromas calcificados en aorta torácica. Arteria pulmonar de calibre conservado, sin defectos de llene intraluminales. Relación de cámaras ventriculares derecha e izquierda menor a 1 Pulmones bien insuflados, sin sombras de condensación. Se observan tres nódulos pulmonares en el LSD, de 6 mm . 5 y 4 mm de diámetro No se observa derrame pleural. No se observan linfonodos aumentados de tamaño. Pequeñas calcificaciones subcarinal y paratraqueal inferior derecha de aspecto inespecifico. Nódulo de 1,3 cm en lóbulo tiroideo derecho.

Impresión diagnóstica:
Examen negativo para TEP Nódulos pulmonares de aspecto indeterminado en LSD. Nódulo tiroideo derecho que se sugiere estudiar en forma dirigida.